TOMOGRAFÍA COMPUTADA DE TÓRAX
HALLAZGOS: Árbol traqueo-bronquial permeable. No observo focos de condensación. No observo nódulos pulmonares de aspecto sospechoso. Enfisema centrolobulillar confluente y enfisema paraseptal de predominio en lóbulos superiores. Opacidades en vidrio esmerilado pulmonares bibasales periféricas asociada a mínimo engrosamiento septal y algunas bronquiectasias cilíndricas, sin panalización. Tenue vidrio esmerilado adyacente a enfisema en el segmento apical del lóbulo superior derecho, inespecífico. Corazón de tamaño normal. Mínima cantidad de líquido pericárdico. Tronco de la arteria pulmonar dilatado, mide 34 mm, resto de grandes vasos de trayecto y calibre normal. Ateromatosis aórtica y coronaria. No observo linfonodos mayores a 10 mm. Esqueleto tóracico sin lesiones destructivas. Tornillos de artrodesis posterior de cuerpovos vertebrales lumbares altos. Aumento difuso de tamaño de la glándula tiroides. Calcificación de 2 mm en el seno renal derecho, no obstructiva., Pequeñas hernias diafragmáticas posteriores con contenido adiposo.
IMPRESIÓN DIAGNÓSTICA: Enfisema pulmonar moderado. Signos de enfermedad pulmonar difusa inicial. Dilatación del tronco de la arteria pulmonar sugerente de hipertensión pulmonar. Ateromatosis aortica y coronaria. Bocio. Nefrolitiasis derecha no obstructiva.